Hallazgos: Tráquea y bronquios principales permeables. En la periferia del segmento lateral del lóbulo inferior derecho se observa un nódulo de 3.8 mm, sin cambios con respecto a examen previo. No se observa aparición de nuevos nódulos. No se observa áreas de condensación ni derrame pleural. Estructuras vasculares mediastínicas de calibre normal. No se observan adenopatías o linfonodos mediastínicos aumentados de tamaño.
Impresión: Control de pequeño nódulo pulmonar sin cambios con respecto a examen previo.